Informe de TC de tórax
Hallazgos: Vía aérea principal permeable. Tubo traqueal bien posicionado. Reexpansión parcial del lóbulo inferior izquierdo. Leve derrame pleural bilateral, mayor a derecha, con leve disminución a izquierda. Drenaje multipropósito en el receso costofrénico lateral izquierdo. Cambios cicatriciales pleuropulmonares anteriores en el lóbulo superior derecho, sin cambios. No se observa imágenes de condensación. Leve enfisema centrolobulillar. Se han hecho evidentes nódulos y densidades centrolobulillares en el segmento superior del lóbulo inferior izquierdo y, en menor medida, en el segmento apicoposterior de lóbulo superior izquierdo. Los nódulos pulmonares y subpleurales sólidos bilaterales en los lóbulos superiores permanecen estables. Grandes vasos mediastínicos de calibre conservado. Calcificaciones parietales aórticas y en el origen de los troncos supraaórticos. Corazón de tamaño normal. Calcificaciones coronarias. No se observa derrame pericárdico. No se identifican linfonodos mediastínicos mayores a 10 mm. Pequeña hernia hiatal por deslizamiento. No se observa lesiones óseas destructivas. Secuelas de fracturas costales bilaterales. Catéter central derecho con extremo distal en vena cava superior. Sonda enteral avanzada en abdomen, con extremo distal en estómago.
Impresión diagnóstica: Opacidades centrolobulillares pulmonares izquierdas, que pueden estar en contexto inflamatorio - Infeccioso. Leve derrame pleural bilateral. Atelectasia del lóbulo inferior izquierdo, de menor cuantía. Resto del estudio sin cambios significativos.